TC DE TÓRAX

HALLAZGOS:
Árbol tráqueo bronquial principal permeable. Bronquiectasias bilaterales, impactación mucosa y atelectasia parcial del LSD sin cambios. Han aparecido focos de relleno alveolar en el LID y nódulos centrolobulillares con morfología de “árbol en brote” bilateral mayor a derecha. No se observan nódulos sospechosos. Banda atelectásica subsegmentaria basal derecha. Derrame pleural derecho marginal. Corazón y grandes vasos sin cambios. No se identifican linfonodos mediastínicos aumentados de tamaño. Esqueleto torácico sin lesiones destructivas.

IMPRESIÓN:
Bronquiectasias bilaterales y atelectasia parcial cicatricial del LSD sin variaciones. Focos de condensación, con mayor probabilidad de origen neumónico, y signos de bronquiolitis infecciosa mayor a derecha. Leve derrame pleural derecho.